Hallazgos:
Hipoinsuflación pulmonar bilateral. Trtáquea y árbol bronquial principal de configuración normal. Finos tractos parenquimatos subpleurales bibasales, con características de fenómenos atelectásicos, pasivos. No se identifica foco de condensación. Nodulo de 6,5 mm en el segmento superior del lobulo inferior derecho. Aorta torácica, arteria pulmonar y troncos supraaórticos permeables, de diámetros normales. Corazón aumentado de tamaño, no se identifica derrame pericárdico. No se identifican adenopatías mediastínicas. Imagen de válvula derivativa ventrículo peritoneal en el plano celular subcutáneo del hemitórax derecho.

Impresión:
Examen sin evidencias de neumonia. Nodulo pulmonar de naturaleza indeterminada. Fenómenos atelectásivos pasivos bibasales.